Descripción de hallazgos: Examen con buena opacificación de la arteria pulmonar y sus ramas. No se evidencian defectos categóricos de llene en el árbol arterial pulmonar compatibles con trombos. Observándose paso filiforme del medio de contraste en las ramas postero-inferiores derechas asociadas a pequeña calcificación que puede estar en contexto de TEP crónico. Tronco de la arteria pulmonar de 33 mm de diámetro. La aorta ascendente mide 38 mm. Como variante anatómica se observa origen de la arteria carótida izquierda a partir del tronco braquicefálico derecho. Se observan placas de ateroma calcificadas en aorta torácica, arterias coronarias y troncos supraaórticos. Cardiomegalia, con aumento de tamaño de la aurícula izquierda. Linfonodos cervical inferior izquierdo aumentado de tamaño, mide 10 mm de diámetro menor, los mediastínicos son de tamaño normal. Superficies pleurales y pericardio sin alteraciones. Árbol traqueo-bronquial principal permeable. En esta adquisición espirada se observa extenso patrón en mosaico de aspecto vascular dado por dilatación de los segmentos intraparenquimatosos de las arterias pulmonares. No se observan imágenes de condensación. Esqueleto torácico sin lesiones traumáticas ni infiltrativas evidentes.
Impresión: Examen sin evidencias de tromboembolismo pulmonar agudo. Signos de hipertensión pulmonar caracterizados por dilatación del tronco de la arteria pulmonar y de ramas segmentarias, asociado a patrón en mosaico de perfusión que pueden estar en el contexto de TEP crónico. Cardiomegalia. Ateromatosis cálcica aórtica, de troncos supraaórticos y de coronarias.